HALLAZGOS:
Árbol tráqueo-bronquial principal permeable. La aorta ascendente mide 33 mm y la descendente 25 mm. El tronco de la arteria pulmonar principal mide 31 mm Pulmones bien insuflados, sin imágenes de condensación ni nódulos mayores de 3 mm. No se observa derrame pleural. No se observa linfonodos mediastínicos aumentados de tamaño. Corazón de tamaño normal.

IMPRESIÓN:
Leve aumento de calibre del tronco de la arteria pulmonar.